Informe de TC de tórax
Hallazgos: Vía aérea principal permeable. No se observa focos de condensación. Atelectasias bibasales. Persisten nódulo pulmonar sólido de 9 mm paracisural en el segmento lateral del lóbulo medio, sin cambios significativos. Persiste nódulo basal izquierdo calcificado, benigno. Imagen quística pulmonar aislada en el lóbulo superior izquierdo de 5 mm. No se observa derrame pleural. Grandes vasos mediastínicos permeables y de calibre conservado. Placas ateromatosas parcialmente calcificadas en aorta y troncos supraaórticos. Corazón aumentado de tamaño a expensas de la aurícula izquierda. Calcificaciones coronarias y en el anillo mitral. No se observa derrame pericárdico. Linfonodos mediastínicos de tamaño normal. Esqueleto torácico sin lesiones destructivas.
Impresión: Nódulo pulmonar derecho estable en tamaño. Ateromatosis aortocoronaria y de troncos supraaórticos. Aumento de tamaño de la aurícula izquierda.